TC DE TÓRAX

HALLAZGOS:
Examen técnicamente adecuado, con buena opacificación de la arteria pulmonar y sus ramas. No se observa defectos de llene en el árbol arterial pulmonar compatibles con trombos. El tronco de la arteria pulmonar de calibre normal, mide 22 mm. Cámaras cardíacas de tamaño conservado, con relación VD/VI menor a 1. Calcificaciones en arterias coronarias. No se observa derrame pericárdico. Aorta torácica de calibre normal, permeable. Árbol tráqueo - bronquial principal permeable. Pulmones con opacidades bilaterales múltiples en todos los lóbulos, en banda y en vidrio esmerilado, de predominio basal y distribución subpleural. Muy pequeños focos de condensación asociados. Derrame pleural laminar bilateral, mayor a izquierda. No se observan adenopatías mediastínicas ni nódulos pulmonares de aspecto sospechoso. Esqueleto torácico sin lesiones de aspecto agresivo. Algunos divertículos de colon sin signos de complicación. Nódulos hipodensos hepáticos y corticales renales derechos, que pueden corresponder a quistes. Cálculos calcificados en ambos senos renales, el mayor a derecha de 9 mm.

IMPRESIÓN:
Examen sin evidencia de tromboembolismo pulmonar. Opacidades pulmonares multifocales, compatibles con diagnóstico de base. Ateromatosis coronaria. Derrame pleural laminar bilateral.